Descripción de hallazgos: Ascenso del hemidiafragma derecho. Vía aérea principal permeable, con engrosamiento difuso de las paredes bronquiales. No se observa focos de condensación ni nódulos pulmonares sospechosos. Superficie pleural lisa, sin derrame. Pequeña hernia diafragmática posterior izquierda, con contenido adiposo. Grandes vasos mediastínicos permeables y de calibre conservado, con elongación de los troncos supraaórticos y placas de ateroma parcialmente calcificadas parietales aórticas. Corazón de tamaño conservado. Calcificaciones en el anillo mitral. Linfonodos mediastínicos de tamaño normal. Esqueleto torácico sin lesiones infiltrativas. Secuelas de fracturas costales a derecha. Cambios degenerativos vertebrales multisegmentarios, más acentuados en la columna cervical inferior.
Impresión diagnóstica: Ateromatosis aórtica.